INFORME DE TC DE TÓRAX

DESCRIPCIÓN DE HALLAZGOS:
Vía aérea principal permeable, con mínimo engrosamiento bronquial y dilatación bronquiolar en lóbulo medio y lóbulo inferior derecho. Imagen de impactación mucosa en región apical izquierda. No se observa focos de condensación. Numerosos pequeños nódulos pulmonares bilaterales, algunos de morfología poligonal y menores de 4 mm (p.ej. imágenes 92, 121, 122, 187, 203, 225, 242, 313), que no han variado significativamente de tamaño. En el nódulo sólido y poligonal de mayor tamaño en el segmento basal posterior del lóbulo inferior derecho de 5 mm (imagen 258), tampoco muestra variación respecto a estudios previos. No han aparecido nuevos nódulos pulmonares. Superficies pleurales y pericardio sin alteraciones. Corazón de tamaño normal. Calcificaciones coronarias. Grandes vasos mediastínicos de calibre y trayecto conservado. No se observa adenopatías mediastínicas. No se aprecia lesiones traumáticas ni destructivas en esqueleto torácico. Discreto retículo y densidades lineales adyacentes a los cambios osteodegenerativos de la columna dorsal.

IMPRESIÓN:
Pequeños nódulos pulmonares bilaterales, estables en tamaño y número respecto a estudios previos. Ateromatosis de vasos coronarios.